TC de tórax
Descripción de hallazgos: El nódulo mediastínico que medía 17 mm. actualmente mide 19 mm. El nódulo mediastínico de 13 mm. actualmente mide 14 mm. Nódulo retroesternal de 19 mm. sin variaciones. Tráquea y bronquios permeables. Parénquima pulmonar sin variaciones. Calcificaciones parietales aórticas y en arterias coronarias. Calcificaciones valvulares aórticas. Corazón de tamaño normal.
Impresión: Leve aumento de tamaño de las adenopatías mediastínicas descritas en examen anterior.